TC de tórax
Hallazgos: Árbol tráqueo-bronquial principal permeable. Grandes vasos mediastínicos de trayecto y calibre normal. Han aparecido varios nodulos pulmonares (al menos 10 a derecha y 3 a izquierda) no mayores de 5 a 6 mm de diámetro. No se observa derrame pleural. No se observa linfonodos mediastínicos aumentados de tamaño. Corazón de tamaño normal.
Impresión diagnóstica: Nodulos pulmonares bilaterales compatibles con metástasis.